Tomografía computada de tórax
Descripción de hallazgos: Árbol traqueo bronquial principal permeable. Pulmones sin imágenes de condensación. No se observa nódulos pulmonares de aspecto sospechoso. La opacidad triangular de aspecto atelectásico del segmento basal anteromedial del LII (imagen 234), sin variaciones respecto a estudios previos. No se observa derrame pleural. Superficies pleurales y pericardio sin lesiones. Corazón de tamaño normal. Calcificaciones coronarias. Grandes vasos mediastínicos son de trayecto y calibre normal. Placas calcificadas en arco aórtico. Linfonodos mediastínicos de tamaño normal. Reservorio de quimioterapia en la pared torácica superior derecha con extremo distal de catéter en la vena cava superior. No se observan lesiones óseas infiltativas. Várices en relación al esófago distal. Este último presenta pared engrosada de forma circunferencial, de aspecto edematoso.
Impresión diagnóstica: Examen sin hallazgos de diseminación torácica. Ateromatosis aortocoronaria.